Informe de TC de tórax

Hallazgos:
Examen técnicamente adecuado, con buena opacificación de la arteria pulmonar y sus ramas. No se observan defectos de llene en el árbol arterial pulmonar compatibles con trombos. Leve dilatación del tronco de la arteria pulmonar, mide 29 mm de diámetro. Ateromatosis calcificada aortica, en su plano valvular y en troncos supraórticos. El resto de los grandes vasos mediastínicos sin alteraciones Leve cardiomegalia a expensas de cámaras izquierdas, con relación VD/VI < 1. Adenopatías paratraqueales superiores e inferiores izquierdas e hiliares de hasta 13 mm, inespecíficas. Adenopatías calcificadas hiliares derechas Leve derrame pleural bilateral, mayor derecha. Árbol traqueo-bronquial principal permeable. Opacidades bilaterales en vidrio esmerilado, con distribución en mosaico, que pudiera corresponder a signos de atrapamiento aéreo. Leve cantidad enfisema pulmonar centrolobulillar y paraseptal bilateral, de predominio lóbulos superiores. No se observan focos de condensación ni nódulos pulmonares de aspecto sospechoso. Atelectasia parcial de ambos lóbulos inferiores. Observan lesiones óseas destructivas en esqueleto torácico.

Impresión:
Examen sin evidencias de tromboembolismo pulmonar. Leve cardiomegalia con crecimiento de cámaras cardíacas izquierdas. Adenopatías mediastínicas derechas e hiliares, inespecífica Leve derrame pleural bilateral mayor derecha. Leve enfisema pulmonar bilateral. Ateromatosis calcificada aórtica, plano valvular aórtico y troncos supraaórticos.